TC de tórax
Hallazgos: Tráquea y bronquios principales permeables. En el parénquima pulmonar se observan solo dos pequeños nódulos de 3 mm, uno de ellos ubicado a nivel de una bifurcación bronquial en el lóbulo medio y otro en una bifurcación a nivel del segmento antero medial del lóbulo inferior izquierdo. En el lóbulo inferior derecho se observa una opacidad nodular de 5 mm, subpleural. Dos bulas aisladas en el pulmón derecho, la mayor de ellas de 1.4 cm. No se observan focos de condensación ni signos de compromiso intersticial. Ateromatosis aórtica. No se observan linfonodos hiliares o mediastínicos aumentados de tamaño. Corazón de tamaño normal. Impresiona existir una hernia hiatal por deslizamiento. Esófago moderadamente distendido y con líquido en su interior. No se observan lesiones óseas. Cambios posquirúrgicos de pared torácica Nódulo tiroídeo derecho de 2.1 cm de diámetro.
Impresión: Ca de mama derecha operado. Cambios post quirúrgicos. Pequeños nódulos pulmonares, más probablemente benignos. Por seguridad se recomienda controlar. Nódulo tiroídeo derecho. Hernia hiatal por deslizamiento.